INFORME DE TC DE TÓRAX
HALLAZGOS: Tráquea y bronquios fuentes permeables. Persiste leve disminución de calibre de los bronquios para los lóbulos inferiores por compresión extrínseca dada por adenopatías hiliares, sin cambios significativos. No se observa imágenes de condensación. Enfisema centroacinar y paraseptal bilateral. Numerosos nódulos pulmonares bilaterales que impresionan de tamaño similar al examen previo. A modo de ejemplo: - Segmento medial del lóbulo medio: 9 mm (previo 9 mm - imagen 140). - Segmento basal medial del lóbulo inferior derecho:14 mm (previo 15 mm - imagen 124). - Segmento anterior del lóbulo superior izquierdo: 14 mm (previo 14 mm - imagen 55). - Lingular inferior: 18 mm (previo 17 mm - imagen 143). No se observa derrame pleural ni neumotórax. Grandes vasos mediastínicos de trayecto conservado. Algunas placas de ateromas parcialmente calcificadas aórticas. La aorta ascendente mide 40 mm. Adenopatías hiliares y mediastínicas bilaterales, algunas con centro hipodenso, sin cambios significativos de tamaño. Corazón aumentado de tamaño, con crecimiento de cavidades derechas y de aurícula izquierda.
IMPRESIÓN: Nódulos pulmonares bilaterales compatibles con implantes secundarios, estables en tamaño. Adenopatías hiliares y mediastínicas sin cambios significativos. Leve dilatación de aorta ascendente y ateromatosis cálcica aórtica. Cardiomegalia. Enfisema pulmonar.